Tomografía computada de tórax
Hallazgos: Examen técnicamente adecuado, con buena opacificación de la arteria pulmonar y sus ramas. Artefacto de movimiento en las bases, lo que limita la evaluación en estos segmentos, en éstas condiciones no se observan defectos de llene compatibles con trombos. Cámaras cardiacas de tamaño conservado, con relación VD/VI < 1. Extensas calcificaciones coronarias. Tronco de la arteria pulmonar de 28 mm de diámetro. Grandes vasos mediastínicos de calibre normal. Elongación de vasos supraaórticos con ateromatosis calcificada. Placas de ateroma mixto en el arco aórtico y aorta descendente. No se observan linfonodos mediastínicos aumentados de tamaño. Superficies pleurales y pericardio sin alteraciones. Árbol traqueo-bronquial principal permeable. Múltiples opacidades pulmonares en vidrio esmerilado asociadas a engrosamiento septal, con aspecto "en empedrado", de distribución periférica con compromiso bilateral de lóbulos superiores e inferiores. Enfisema pulmonar paraseptal leve, de discreta mayor extensión y trazas de enfisema centroacinar, sin cambios. Esqueleto torácico sin lesiones de aspecto agresivo. Fracturas de aspecto antiguo de el aspecto anterior de la 5a, 6a y 7ma costillas izquierdas.
Impresión diagnóstica: Examen sin evidencias de tromboembolismo pulmonar. Hallazgos altamente sugerentes de neumonía por COVID 19. Ateromatosis aortocoronaria y de vasos supraaórticos. Enfisema pulmonar. Fracturas antiguas costales izquierdas.